Hallazgos:
Árbol traqueo-bronquial principal permeable. Nódulo sólido de 3 mm en el segmento ápico posterior del lóbulo superior izquierdo (imagen 59). Nódulo sólido de 4 mm en el segmento apical del lóbulo superior derecho (imagen 38). No se observa imágenes de condensación. Atelectasia subsegmentaria apical derecha. Superficies pleurales y pericardio sin alteraciones. Corazón de tamaño normal. Calcificaciones coronarias. Grandes vasos mediastínicos de trayecto y calibre normales. Ateromatosis cálcica aórtica. Extensas calcificaciones del anillo mitral. No se observa linfonodos mediastínicos aumentados de tamaño. Esqueleto torácico sin lesiones traumáticas ni infiltrativas evidentes.

Impresión:
Pequeños nódulos pulmonares de naturaleza indeterminada. Ateromatosis cálcica aortocoronaria.